Informe de TC de tórax

Descripción de hallazgos:
Respecto a tomografía previa se han resuelto prácticamente de forma completa los numerosos focos nodulares de condensación bilaterales de localización predominante periférica y en lóbulos superiores, que eran sugerentes de neumonía en organización. En este control sólo se observan escasas opacidades periféricas residuales en banda en regiones apicales. Solamente persisten tenues opacidades en vidrio esmerilado peribronquiales y en la periferia de las regiones superiores. No se aprecian bronquiectasias significativas ni panalización. No han aparecido nuevos focos de condensación ni nódulos pulmonares de carácter sospechoso. Vía aérea central principal permeable. Corazón de tamaño normal. Superficies pleurales y pericardio sin alteraciones. Grandes vasos mediastínicos de calibre y trayecto conservado. Linfonodos mediastínicos e hiliares de tamaño normal. Esqueleto torácico sin lesiones agresivas evidentes. Nódulos tiroideos hipodensos bilaterales, con uno mayor a izquierda de 11 mm, sin cambios.

Impresión:
Enfermedad pulmonar difusa con patrón sugerente de neumonía organizada, que muestra resolución prácticamente completa de los focos de condensación bilaterales, persistiendo sólo algunas opacidades en vidrio esmerilado periférico y peribroncovasculares en regiones superiores. Nódulos tiroideos laterales.